Tomografía computada de tórax
Antecedentes clínicos: Sospecha de COVID 19. Insuficiencia hepática aguda.
Hallazgos: Vía aérea superior libre que es principales permeables. Calibre conservado. Corazón de configuración normal. No se observa derrame pericárdico. No se identifican adenopatías hiliares ni mediastínicas. Aumento de tamaño del tiroides, estructura heterogénea, seudonodular. Quiste aéreo en relación al plano cisural derecho de 22 mm. No se observa foco de condensación, masas ni nódulos sólidos no calcificado de carácter sospechoso. No se reconocen áreas de opacidad determinado mal delimitadas. No hay derrame pleural ni neumotórax. Compromiso degenerativo leve de la columna dorsal.
Impresión: Aumento de tamaño del tiroides, de estructura heterogénea, seudonodular. Estudiar con ecografía. Quiste aéreo en relación al plano cisural derecho. Resto sin hallazgos significativos.